Tomografía computada de tórax
Hallazgos: Vía aérea principal permeable. Leve engrosamiento las paredes bronquiales. Escasas secreciones traqueales bajas y en el bronquio fuente izquierdo, que se movilizan tras las maniobras de tos. Pequeños nódulos centrolobulillares la mayoría subsólidos de predominio biapical. No se observan focos de condensación ni nódulos sospechosos. Nódulo subpleural poligonal del lóbulo medio (imagen 231), con características de linfonodo intrapulmonar. Trazas de enfisema centroacinar. Atelectasia subsegmentaria del lóbulo inferior derecho. Superficies pleurales sin alteraciones. Corazón de tamaño normal. Pericardio fino. Grandes vasos mediastínicos de trayecto calibre normal. Placas de ateroma cálcicas parietales aórticas. No se observan linfonodos mediastínicos aumentados de tamaño. Tampoco hay evidencia de lesiones óseas de aspecto agresivo. Pequeño divertículo duodenal sin signos de complicación.
Impresión: Enfisema pulmonar leve y algunos signos de bronquiolitis respiratoria asociada al hábito tabáquico. Atelectasia subsegmentaria del lóbulo inferior derecho. Ateromatosis aórtica.